DESCRIPCIÓN DE HALLAZGOS: Examen con artefacto de movimiento y realizado en espiración, presenta buena opacificación de la arteria pulmonar y sus ramas. No se observan defectos de llene en el árbol arterial pulmonar compatibles con trombos. Tronco de la arteria pulmonar de 27 mm de diámetro. Cámaras cardiacas de tamaño conservado, con relación VD/VI < 1. Pericardio sin alteraciones. Calcificación de la válvula aortica. Grandes vasos mediastínicos sin alteraciones. Ateromatosis calcificada aórtica. No se observan linfonodos mediastínicos aumentados de tamaño. Superficies pleurales y pericardio sin alteraciones. Árbol traqueo-bronquial principal permeable. Tubo traqueal a 30 mm de la carina. Leve ascenso del hemidiafragma izquierdo. Atelectasia cicatrizal completa del LSI y parcial del LSD, asociadas a bronquiectasias con contenido aéreo y bronquiolectasias, sin cambios. No se observan imágenes de condensación. Esqueleto torácico sin lesiones destructivas ni infiltrativas evidentes. Sonda enteral avanzada abdomen.
IMPRESIÓN DIAGNÓSTICA: Examen sin evidencias de tromboembolismo pulmonar. Resto del estudio sin cambios significativos.